TC de tórax

Hallazgos:
Árbol traqueo-bronquial principal permeable. Nódulo de 3 mm en el segmento basal lateral del LII (imagen 99). Cambios postquirúrgicos en el pulmón derecho caracterizado por bandas parenquimatosas densas. Superficies pleurales y pericardio sin alteraciones. Corazón de tamaño normal. Disminución de calibre de la vena yugular izquierda distal y vena innominada, con presencia de colaterales mediastínicas, posiblemente por trombosis venosa crónica. Grandes vasos mediastínicos de trayecto y calibre normales. No se observan linfonodos mediastínicos aumentados de tamaño. Secuela de fractura del séptimo arco costal derecho. Esqueleto torácico sin otras lesiones traumáticas ni infiltrativas evidentes. Reservorio de quimioterapia pectoral derecho con extremo en vena cava superior.

Impresión:
Pequeño nódulo pulmonar izquierdo de naturaleza indeterminada.